Tomografía computada de tórax

Hallazgos:
Árbol tráqueo-bronquial principal permeable. Grandes vasos mediastínicos de trayecto y calibre normal. Pulmones bien insuflados, sin imágenes de condensación. Nódulos pulmonares bilaterales sin variaciones significativas. No se observa derrame pleural. No se observa linfonodos mediastínicos aumentados de tamaño. Corazón de tamaño normal. Catéter de quimioterapia con extremo distal en vena cava superior.

Impresión:
Control de nódulos pulmonares subcentimétricos sin variaciones significativas.